Descripción de hallazgos:
Árbol traqueo-bronquial principal permeable. Pulmones sin imágenes de condensación, cambios post actínicos en el lóbulo superior izquierdo, de similares características. Nódulo del segmento basal posterior del lóbulo inferior derecho de menor tamaño y densidad, actualmente mide 5 mm y anteriormente 6 mm (imagen 191), restantes nódulos pulmonares sin variaciones. No han aparecido nuevos nódulos. No se observa derrame pleural, opacidades nodulares en las cisuras derechas sin cambios. Corazón de tamaño normal. Superficie pericárdica sin alteraciones. Grandes vasos mediastínicos de trayecto normal. Extensa ateromatosis cálcica aórtica, coronaria, y de vasos supraaórticos. No se observan linfonodos mediastínicos mayores de 10 mm. Sin cambios de linfonodo mamario interno derecho. Nódulo axilar derecho de 20 mm, sin cambios. Calcificaciones mamarias izquierdas de similares características. Persiste esclerosis del cuerpo vertebral de L1 y parcial de T12 sin cambios. Pequeña hernia hiatal por deslizamiento. Clips metálicos en región pectoral derecha.

Impresión:
Nódulos pulmonares bilaterales, uno de ellos de leve menor tamaño. Resto del estudio sin cambios significativos.